TC de tórax

Antecedentes:
CA esófago de tercio medio.

Descripción de hallazgos:
Tráquea y bronquios permeables, de calibre conservado. Parénquima pulmonar sin focos de condensación ni nódulos sospechosos. No se observa derrame pleural. Aorta ascendente de diámetro de hasta 40 mm. La aorta descendente mide 28 mm. Tronco de arteria pulmonar de calibre normal. Corazón aumentado de tamaño. Prótesis valvular aórtica. No se observan linfonodos mediastínicos o hiliares aumentados de tamaño. El esófago es de morfología, tamaño y grosor parietal conservado. No se observan adenopatías periesofágicas. Nódulo tiroideo derecho de 3 cm de diámetro. Cambios degenerativos de columna dorsal. Suturas metálicas esternales.

Impresión:
Examen sin hallazgos sugerentes de diseminación secundaria en el tórax. Leve dilatación de aorta ascendente. Cardiomegalia. Nódulo tiroideo derecho.